Informe de TC de tórax

Descripción de hallazgos:
Árbol tráqueo-bronquial permeable. No se observa focos de condensación. Pequeño nódulo calcificado en el segmento basal posterior izquierdo de 3 mm (imagen 172). No se identifica nódulos pulmonares sospechosos. Superficies pleurales y pericardio sin alteraciones. Corazón de tamaño normal. Grandes vasos mediastínicos de trayecto y calibre normales. No se observan linfonodos mediastínicos aumentados de tamaño. Esqueleto torácico sin lesiones. Pequeño foco de enostosis en el 6° arco costal posterior izquierdo.

Impresión:
Sa